TOMOGRAFÍA COMPUTADA DE TÓRAX
HALLAZGOS: Examen limitado por artefacto de movimiento. Examen técnicamente adecuado, con buena opacificación de la arteria pulmonar y sus ramas. No se observan defectos de llene en el árbol arterial pulmonar compatibles con trombos. Tronco de la arteria pulmonar de 25 mm de diámetro. Cámaras cardiacas de tamaño conservado, con relación VD/VI menor a 1. Superficie pericárdica sin alteraciones. Grandes vasos mediastínicos de calibre conservado. No se observan linfonodos mediastínicos ni axilares aumentados de tamaño. Leve derrame pleural derecho. No se observa derrame pleural izquierdo. Árbol traqueo-bronquial principal permeable. Ha progresado el patrón condensante, que sigue siendo de predominio periférico y posterior asociado a las opacidades en vidrio esmerilado, con compromiso de todos los lóbulos pulmonares, mayor a derecha. En esqueleto torácico no se observa lesiones óseas destructivas. Colecistolitiasis.
IMPRESIÓN DIAGNÓSTICA: Examen sin evidencias de tromboembolismo pulmonar. Aumento del compromiso pulmonar multifocal, con progresión del patrón condensante. Leve derrame pleural derecho. Resto del estudio sin cambios significativos.